Tomografía computada de tórax
Descripción de hallazgos: Examen técnicamente adecuado, con buena opacificación de la arteria pulmonar y sus ramas. No se observan defectos de llene en el árbol arterial pulmonar compatibles con trombos. Tronco de la arteria pulmonar mide 33 mm de diámetro, levemente dilatado. Cámaras cardíacas ventriculares de tamaño conservado. Leve dilatación de aurícular izquierda. Derrame pericárdico moderado, de leve mayor cuantía con un espesor de 19 mm. Ateromatosis aórtica. No han aparecido focos de condensación ni nódulos sospechosos. Pulmones hipoinsuflados. Persisten las opacidades en vidrio esmerilado bilateral, de similar distribución. No se identifica derrame pleural. Adenopatías paratraqueales inferiores derechas, sin cambios. Se ha instalado una vía venosa central de inserción periférica izquierda, con extremo distal insinuada en vena cava superior.
Impresión diagnóstica: Examen negativo para TEP. Leve aumento del derrame pericárdico. Dilatación de la arteria pulmonar. Tenue vidrio esmerilado parcheado bilateral, sin variación significativa.